INFORME DE TC DE TÓRAX

DESCRIPCIÓN DE HALLAZGOS:
Vía aérea principal permeable. No se observa focos de condensación ni nódulos pulmonares mayores de 4 mm. No se observa derrame pleural. Grandes vasos del mediastino permeables y de calibre conservado. Corazón de tamaño normal. No se observa adenopatías axilares. Las adenopatías retrocrurales previamente descritas, aparentemente por extensión desde el retroperitoneo, han disminuido levemente de tamaño. Restantes linfonodos mediastínicos de tamaño normal. Esqueleto torácico sin lesiones destructivas.

IMPRESIÓN:
Leve disminución de tamaño de las adenopatías retrocrurales.